Descripción de hallazgos: Tráquea y bronquios principales permeables, signos de lobectomía a derecha. Múltiples nódulos pulmonares bilaterales, los cuales permanecen de similar tamaño, a modo de ejemplo nódulo del segmento apical del lóbulo superior derecho mide 5 mm (imagen 37), nódulo en segmento anterior del lóbulo superior derecho mide 5 mm (imagen 52); en este mismo segmento otro nódulo de 6 mm (imagen 73). El resto de los nódulos pulmonares visibles permanecen de similar tamaño y no han aparecido nuevos nódulos ni signos de linfangitis. Persiste patrón en mosaico bilateral con disminución de la vascularización compatible con bronquiolitis obliterativa. Corazón de tamaño normal. Escasas calcificaciones de la aorta torácica. Arteria pulmonar mide 27 mm. No observo adenopatías mediastínicas, hiliares, ni supraclaviculares. Secuelas de fracturas costales derechas consolidadas. Calcificaciones en el plano de la pleura derecha.
Impresión diagnóstica: Control de nódulos pulmonares, que han permanecido estables.